TC de tórax

Descripción de hallazgos:
Tráquea y bronquios principales permeables. Estructuras vasculares mediastínicas de trayecto y calibre normales. Escasas placas calcificadas en las paredes aórticas. No se observa linfonodos mediastínicos aumentado de tamaño. Escasos elementos de fibrosis peri osteofitos en el lóbulo superior derecho y lóbulo inferior derecho. Pequeña opacidad focal subsólida en el segmento apicoposterior de lóbulo superior izquierdo de 7 mm de diámetro. Corazón de tamaño normal. Pericardio fino.

Impresión:
Nódulo sólido del lóbulo superior izquierdo de naturaleza indeterminada. Ateromatosis aórtica leve.